TC DE TÓRAX
HALLAZGOS: Se observan dos vias venosas centrales , una ingresando por la vena yugular izquierda y la otra ingresando por la vena subclavia izquierda y ambas con extremo distal en vena cava superior. Tubo endotraqueal, con su extremo distal a aproximadamente 23 mm de la carina. Sonda nasogastrica con su extremo distal infradiafragmatico. Porciones visibles del árbol-traqueo bronquial principal, permeables. Se observa aumento del derrame pleural en forma bilateral, mayor a izquierda, asociado a condensación y atelectasia de ambos lóbulos inferiores. Persiste opacidad en vidrio esmerilado bilateral, de predominio perihiliar y con gradiente cefalo-caudal, asociada a engrosamiento peribroncovascular de predominio caudal. Se observa disminución del engrosamiento septal en relación al examen previo. Opacidad focal subpleural en vidrio esmerilado en el segmento anterior del LSI, que mide 14 mm, inespecífica. Corazón levemente aumentado de tamaño. Moderado derrame pericardico. Grandes vasos mediastinicos de trayecto y calibre normales. Como variante anatomica se aprecia origen aortico de la arteria vertebral izquierda. Aumento de la densidad del tejido adiposo mediastinico, lo que dificulta la evaluación de las estructuras mediastinicas. Gran aumento difuso de la densidad del tejido celular subcutaneo. Esqueleto torácico sin lesiones.
IMPRESIÓN: Signos de edema pulmonar agudo, asociado a derrame pleural bilateral con condensación y atelectasias pasivas de ambos lóbulos inferiores, mayor a izquierda. Opacidad en vidrio esmerilado en el LSI, inespecífica. Moderado derrame pericardico. Signos de edema del tejido celular subcutaneo.